DESCRIPCIÓN DE HALLAZGOS:
Adecuado contraste de arteria pulmonar y ramas principales. No se observa defecto de llene sugerente de trombos. El tronco de la arteria pulmonar es de calibre normal, mide aproximadamente 23 mm. Aorta ascendente de calibre conservado. Dilatación de aorta descendente, con endoprótesis que se ubica desde la aorta descendente proximal hasta distal al origen de las arterias renales, la que se encuentra parcialmente trombosada hacia la periferia. Origen de los troncos supraaórticos permeables. Ateromatosis cálcica de troncos supraaórticos y de la aorta, especialmente en al región del arco. Corazón de tamaño normal. Calcificaciones en arterias coronarias. Linfonodos mediastínicos de tamaño normal. Vía aérea principal permeable. No se observan focos de condensación. Bandas atelectásicas en el lóbulo inferior izquierdo. No se observa derrame pleural. Pequeña hernia diafragmática posterior derecha con contenido adiposo.

IMPRESIÓN:
Examen sin evidencias de tromboembolismo pulmonar. Ateromatosis cálcica aórtica y de troncos supraaórticos. Dilatación de la aorta descendente, con endoprótesis parcialmente trombosada en la periferia. Ateromatosis cálcica de arterias coronarias.